TOMOGRAFÍA COMPUTADA DE TÓRAX

HALLAZGOS:
Árbol traqueo bronquial principal de calibre conservado y permeable. Nódulo de 4 mm en el segmento basal posterior del lóbulo inferior derecho. Nódulo de 2 mm en el segmento apico posterior del lóbulo superior izquierdo. Pequeña banda atelectásica plana basal derecha. No se observa derrame pleural ni neumotórax. Aorta torácica, tronco de arteria pulmonar y troncos arteriales supraaórticos de calibres conservados. Múltiples placas calcificadas parietales aórticas. Como variante la carótida izquierda nace de un tronco común con la carótida derecha y la subclavia derecha Corazón aumentado de tamaño a expensas de la aurícula izquierda Calcificaciones a nivel de arterias coronarias y en anillo valvular aórtico.

IMPRESIÓN:
Nódulos pulmonares de naturaleza indeterminada. Ateromatosis cálcica aórtica y coronaria. Cardiomegalia.